Descripción de hallazgos:
Árbol traqueo-bronquial principal permeable. Pulmones adecuadamente insuflados, sin imágenes de condensación ni nódulos mayores 4 mm. Moderado a severo enfisema centrolobulillar y paraseptal de predominio en lóbulos superiores. Bandas retractiles fibroapicales de aspecto cicatricial. Superficies pleurales y pericardio sin alteraciones. Corazón de tamaño normal con relación VD/VI <1. Grandes vasos mediastínicos de trayecto y calibre normales y permeables. Placas ateromatosas en el arco aórtico y aorta descendente. No se observan trombos en la circulación pulmonar en este control. Actualmente no se identifica nódulo en el segmento anterior del lóbulo inferior derecho (imagen 90) Adenopatía paratraqueal derecha de 7,5 mm (imagen 35), previamente medía 8 mm. Adenopatía paratraqueal derecha de 6 mm (imagen 51), previamente medía 5 mm. Adenopatía paratraqueal derecha de 8 mm (imagen 52), previamente medía 8 mm. Tiroides heterogénea con nódulos de hasta 4 mm a derecha. Esqueleto torácico sin lesiones óseas traumáticas ni destructivas evidentes.

Impresión:
Control de neoplasia diseminada con implantes nodales en el mediastino sin cambios significativos respecto a examen previo. Moderado a severo enfisema pulmonar. Ateromatosis de la aorta torácica. Tiroides heterogénea. Evaluar en forma dirigida.